Tomografía computada de tórax
Hallazgos: Se logra buen contraste de la arteria pulmonar y sus ramas. No se evidencian defectos de llene sugerente de trombo . Árbol tráqueo-bronquial principal permeable. Grandes vasos mediastínicos de trayecto y calibre normal. Pulmones bien insuflados, sin imágenes de condensación ni nódulos. Bandas atelectasicas subsegmentarias basales izquierdas. Leve enfisema centroacinar bilateral. Áreas de hipoperfusión pulmonar asociado a engrosamiento bronquial de predominio en segmentos superiores de ambos lóbulos inferiores y en lóbulo superior derecho. No se observa derrame pleural. No se observa linfonodos mediastínicos aumentados de tamaño. Corazón de tamaño normal. Hernia hiatal. Bocio nodular izquierdo.
Impresión: Examen negativo para TEP. Hallazgos descritos en parénquima pulmonar son indicativos de bronquiolitis constrictiva posiblemente post infecciosa. Hernia hiatal. Bocio nodular izquierdo.